Tomografía computada de tórax

Hallazgos:
Corazón y vasos del mediastino de calibre y trayecto normales. No observo adenopatías mediastínicas. Tráquea y bronquios principales permeables. Foco extenso de consolidación en el segmento apical posterior del lóbulo superior izquierdo. Múltiples nódulos pulmonares mal delimitados de distintos tamaños, el mayor corresponde a un nódulo de 15 mm en lóbulo superior derecho (imagen 114) no observo lesiones pulmonares cavitadas. Opacidades de esmerilado parcheadas en ambos lóbulos superiores. Engrosamiento liso de los septos interlobulillares compatible con edema intersticial bilateral. Atelectasia pasiva parcial de ambos lóbulos inferiores. Derrame pleural laminar bilateral sin realce de la hojas pleurales. No se demostró una lesión ósea destructiva.

Impresión:
Múltiples nódulos pulmonares que en el contexto plantean émbolos sépticos. Un foco de consolidación bilaterales de aspecto inflamatorio - Infeccioso. Signos de edema pulmonar intersticial. Leve derrame pleural.